Hallazgos:
Árbol traqueo-bronquial principal permeable. Opacidades lineales y nodulares, en algunas áreas parcialmente confluentes, con atenuación en vidrio esmerilado, en la periferia del campo pulmonar derecho, predominantemente en lóbulo superior. En el segmento apical derecho estas opacidades se asocian a leve engrosamiento pleural. Bronquiolectasias por tracción aisladas. Foco de vidrio esmerilado peribroncovascular en el segmento basal posterior del lóbulo inferior derecho. Micronódulos centrolobulillares en lóbulo superior derecho y lóbulo medio. No se observa nódulos pulmonares de carácter sospechoso. No se observa derrame pleural. Corazón de tamaño normal. Pericardio sin alteraciones. Grandes vasos mediastínicos de trayecto y calibre normales. No se observa linfonodos mediastínicos, axilares ni de las cadenas mamarias aumentados de tamaño. Esqueleto torácico con leves cambios degenerativos multisegmentarios. No se observa lesiones destructivas. Cambios post quirúrgicos en la región mamaria y axilar derechas. Pequeña hernia hiatal por deslizamiento.

Impresión diagnóstica:
Los hallazgos descritos en el pulmón derecho pueden estar en contexto de neumonitis post radiación o ser de etiología inflamatoria. Pequeña hernia hiatal. Sin evidencia de diseminación secundaria.